Hallazgos: Árbol tráqueo-bronquial principal permeable. Grandes vasos mediastínicos de calibre normal. Arteria subclavia derecha aberrante. Ha aparecido un nodulo de 5 mm en el segmento lingular inferior. No se observa derrame pleural. No se observa linfonodos mediastínicos aumentados de tamaño. Corazón de tamaño normal.
Impresión diagnóstica: Nódulo pulmonar de aparición reciente, compatible con metástasis.